TC DE TÓRAX
HALLAZGOS: Tráquea y bronquios principales permeables. No se identifican imágenes de condensación. El tronco arteria pulmonar se encuentra levemente dilatado, mide hasta 32 mm de diámetro. El resto de los grandes vasos mediastínicos de calibre y trayecto conservados. Moderado a severo derrame pleural bilateral, asociado a la presencia de vidrio esmerilado difuso en forma bilateral y tenue engrosamiento septal mas marcado en língula. Corazón de tamaño normal. Leve derrame pericárdico. Linfonodos mediastínicos y periesofágicos menores a 10 mm. En los cuerpos vertebrales 3º, 7° y 9° se observan lesiones osteolíticas, que comprometen en el muro posterior en su aspecto inferior, que no se encontraban en el estudio previo. Considerar implantes secundarios.
IMPRESIÓN: Moderado a severo derrame pleural bilateral, con signos de congestión. Leve derrame pericárdico. Lesiones osteolíticas de los cuerpos vertebrales torácicos, sugerentes de implantes secundarios. Leve dilatación del tronco de la arteria pulmonar.